HALLAZGOS:
Se obtuvo moderada opacificación del territorio arterial pulmonar con la inyección de contraste endovenoso. En estas condiciones se identifica un tronco de la arteria pulmonar de 24 mm, sin presentar defectos de llene que sugieran trombo hasta las ramas segmentarias. La tráquea y los bronquios principales se ven permeables, los parénquima pulmonares bien insuflados, no muestran imágenes de consolidación o nódulos. No hay derrame pleural ni neumotorax. Aorta torácica de calibre normal. Corazón de tamaño normal, sin dilatación de ventrículo derecho. Las imágenes de abdomen superior muestran hígado graso.

IMPRESIÓN DIAGNÓSTICA:
Sin evidencias de tromboembolismo pulmonar actual. Hígado graso.